Descripción de hallazgos: Nódulo tiroideo derecho, calcificado. Árbol tráqueo-bronquial principal permeable, con calcificaciones en cartílagos traqueales. Grandes vasos mediastínicos de trayecto normal, con calcificaciones parietales en arco áortico y vasos supra aórticos. En sus diámetros mayores, la Aorta ascendente mide 39 mm., la Aorta descendente 22 mm. y el tronco de la arteria pulmonar 26 mm. Pulmones sin imágenes evidentes de condensación. Pequeño nódulo en cisura menor de 4 mm. Bandas atelectásicas bibasales. No se observa derrame pleural. No se observa linfonodos mediastínicos aumentados de tamaño. Corazón de tamaño normal. Se observa en el aspecto anterolateral derecho del mediastino, y en relación directa con el pericardio, imagen ovalada, de densidad liquida, sin realce, de bordes bien definidos, que mide en sus diámetros mayores 25 x 55 x 85 mm. respectivamente.
Impresión: Lesión quística paracardiaca derecha, compatible con quiste pericardico. Aorta ascendente de diámetro normal alto.